Informe de TC de tórax

Descripción de hallazgos:
Árbol tráqueo-bronquial principal permeable. Grandes vasos mediastínicos de trayecto y calibre normal. Pulmones bien insuflados, sin imágenes de condensación Bandas atelectásicas basales mayor a izquierda Nódulo sólido de 5 mm en segmento anterior del LII. Nódulo mal delimitado en segmento superior del LID de 5 mm. No se observa derrame pleural. Adenopatía anterior al tronco venoso a derecha de 14 mm y conglomerado de adenopatías paratraqueales altas izquierdas de hasta 24 mm., estas últimas con área de necrosis central. Corazón de tamaño normal. Engrosamiento parietal concéntrico de aspecto tumoral del tercio medio del esófago, que se extiende por aproximadamente 10 cm. en eje craneocaudal.

Impresión:
Engrosamiento del esófago de aspecto neoplásico. Adenopatías en mediastino superior Nódulos pulmonares (2).